TC DE TÓRAX

DESCRIPCIÓN DE HALLAZGOS:
Banda parenquimatosa en el segmento superior del lóbulo inferior derecho y atelectasias subsegmentarias bibasales. No se observa nódulos sospechosos. Leve derrame pleural bilateral. Corazón de tamaño normal. Leve derrame pericárdico. Grandes vasos mediastínicos de calibre y trayecto conservado. Mínima ateromatosis cálcica en aorta descendente. Adenopatía axilar derecha de 22 x 12 mm. Pequeñas adenopatías calcificadas paratraquel derecha e hiliar izquierda. Esqueleto torácico sin lesiones de aspecto agresivo. Atrofia renal bilateral. Nódulo en tejido celular subcutáneo prepectoral derecho de 12 mm, indeterminado.

IMPRESIÓN:
Adenopatía axilar y nódulo subcutáneo prepectoral derechos, inespecíficos. Leve derrame pericárdico y pleural bilateral. Atelectasias subsegmentarias bibasales y banda parenquimatosa en LID. Mínima ateromatosis aórtica.